TC de tórax

Hallazgos:
Árbol traqueobronquial principal permeable, con desviación de la tráquea superior contralateral a la lesión en estudio. Moderado engrosamiento bronquial difuso y algunas escasas secreciones traqueales. No identifico focos de condensación ni nódulos pulmonares de aspecto sospechoso. Moderado enfisema centrolobulillar confluente y paraseptal leve de predominio en lóbulos superiores. Bandas atelectásicas en lóbulo medio y língula. No se observan focos de condensación ni nódulos sospechosos. Lesión tiroidea predominantemente quística, tabicada y con calcificaciones, que mide aproximadamente 100 x 75 mm en su diámetros axiales principales y se insinúa levemente hacia el aspecto superior del mediastino anterior (o prevascular), cuya extensión intratorácica se localiza posterior al manubrio esternal, anterior a la arteria subclavia izquierda y por sobre la vena innominada. Superficies pleurales y pericardio sin alteraciones. Corazón de tamaño normal. Tronco pulmonar mide 28 mm. Aorta torácica de calibre normal, con placas ateromatosas mixtas en el arco y aorta descendente. Algunas placas hipodensas se extienden hacia los troncos supraaórticos. Como variante anatómica existe origen de la arteria vertebral izquierda desde el arco aórtico. No se observan linfonodos mediastínicos mayores a 10 mm. Esqueleto torácico sin lesiones de aspecto agresivo. Foco de enostosis en cuerpo vertebral de T11. En segmentos visibles del abdomen se identifica una lesión cortical de 11 mm en el polo superior del riñón izquierdo de mayor densidad que el parénquima, no caracterizable completamente en este estudio. Aumento de atenuación del tejido adiposo perirrenal bilateral, inespecífico.

Impresión:
Lesión tiroidea predominantemente quística de extensión limitada al aspecto superior del mediastino anterior (prevascular). Moderado enfisema pulmonar. Ateromatosis aortica y de vasos supraaórticos. Lesión focal hiperdensa en polo superior del riñón izquierdo que debe ser estudiada forma dirigida. Puede corresponder a una lesión sospechosa de neoplasia o un quiste con contenido denso.